Tomografía computada de tórax

Descripción de hallazgos:
Examen técnicamente adecuado, con buena opacificación de la arteria pulmonar y sus ramas. No se observan defectos de llene en el árbol arterial pulmonar compatibles con trombos. Tronco de la arteria pulmonar de24 mm de diámetro. Cámaras cardiacas de tamaño conservado, con relación VD/VI < 1. Aorta permeable, de calibre normal, con un trombo excéntrico y redondeado de 15 mm en su porción descendente.. No se observan linfonodos mediastínicos ni hiliares aumentados de tamaño. No se observa derrame pleural ni pericárdico. Árbol traqueo-bronquial principal permeable. Pulmones adecuadamente insuflados, sin imágenes de condensación ni nódulos.

Impresión:
Trombosis focal en la aorta descendente. Examen sin evidencias de tromboembolismo pulmonar.